TC de tórax

Descripción de hallazgos:
Árbol traqueo-bronquial principal permeable. Bronquiectasias cilíndricas bilaterales y algunas quísticas, de predominio en lóbulo superior derecho, lóbulo medio y língula, algunas de ellas con tapones mucosos, asociadas a nódulos centrolobulillares, con escaso árbol en brote. Atrapamiento aéreo mayor en língula y lóbulo medio. No se observan focos de condensación ni nódulos mayores a 4 mm. Superficies pleurales y pericardio sin alteraciones. Corazón de tamaño normal. Grandes vasos mediastínicos de trayecto y calibre normales. No se observan linfonodos mediastínicos aumentados de tamaño. Esqueleto torácico sin lesiones.

Impresión diagnóstica:
Bronquiectasias bilaterales y algunos signos inflamatorios bronquiales. Signos de bronquiolitis constrictiva.